TOMOGRAFÍA COMPUTADA DE TÓRAX

DESCRIPCIÓN DE HALLAZGOS:
Árbol tráqueo-bronquial principal permeable. Grandes vasos mediastínicos de trayecto y calibre normal. Pulmones de volumen conservado, sin imágenes de fibrosis pulmonar. En ambos lóbulos superiores se observa escasas densidades centrolobulillares y pequeños focos de atenuación en vidrio esmerilado. Pequeño quiste de paredes finas y contenido aéreo en el lóbulo inferior izquierdo, de 10 mm de diámetro. No se observa derrame pleural. No se observa linfonodos mediastínicos aumentados de tamaño. Corazón de tamaño normal.

IMPRESIÓN:
Sin evidencias de fibrosis pulmonar. Las densidades descritas en los lóbulos superiores posiblemente guardan relación con un cuadro inflamatorio/infeccioso.